Tomografía computada de tórax
Hallazgos: Vía aérea principal permeable. Cambios fibrocicatriciales del parénquima pulmonar bilateral, con bronquiectasias-bronquiolectasias por tracción, mayores a izquierda, asociados a múltiples opacidades centrolobulillares en vidrio esmerilado, confluentes y periféricas, que predominan en los segmentos basales y superior del lóbulo inferior derecho. No se observa panal. Atelectasia segmentaria basal posterior izquierda, con algunas imágenes quísticas de hasta 28 mm en el parénquima pulmonar adyacente. No se observa derrame pleural. Escaso neumotórax anterior derecho. Pericardio sin alteraciones. Corazón de tamaño normal. Grandes vasos mediastínicos de calibre normal. No se observan linfonodos mediastínicos aumentados de tamaño. Incurvación escoliótica dorsolumbar severa, de convexidad a izquierda.
Impresión diagnóstica: Enfermedad pulmonar difusa con elementos de fibrosis, inconsistente con UIP, asociada a múltiples focos centrolobulillares en vidrio esmerilado de aspecto inflamatorio - infeccioso. Atelectasia segmentaria basal posterior izquierda. Leve neumotórax derecho. Incurvación escoliótica dorsolumbar severa, de convexidad a izquierda.